Hallazgos: Árbol traqueo bronquial principal permeable con engrosamiento bronquial difuso. Engrosamiento septal liso bilateral de aspecto congestivo. Atelectasia casi completa del lóbulo inferior derecho y parcial del segmento lateral del lóbulo medio. Derrame pleural bilateral, de moderada cuantía a derecha y leve a izquierda. No se observa neumotórax ni derrame pericárdico. Corazón de tamaño normal. Ateromatosis coronaria. Tronco de la arteria pulmonar de calibre normal. Grandes vasos mediastínicos de trayecto y calibre normal. Ateromatosis cálcica de la aorta y de vasos supraaórticos sin cambios. Persiste algunas linfonodos mediastínicos e hiliares de hasta 10 mm de diámetro menor, de carácter inespecífico. Espondilosis dorsal. Secuela de fractura de clavícula derecha. No se observan otras lesiones óseas traumáticas ni destructivas evidentes. Adenoma suprarrenal derecho de 16 mm, sin cambios.
Impresión: Signo de congestión pulmonar. Derrame pleural bilateral, de moderada cuantía a derecha y leve a izquierda. Atelectasia casi completa del lóbulo inferior derecho y parcial del lóbulo medio. Ateromatosis aortocoronaria y de vasos supraaórticos, sin variación significativa. Espondilosis dorsal. Adenoma suprarrenal derecho sin cambios